TC de tórax
Hallazgos: Árbol tráqueo-bronquial principal permeable. Secreciones en la traquea. Grandes vasos mediastínicos de trayecto y calibre normal. Aorta elongada Derrame pleural bilateral mayor al lado derecho asociado a condensación atelectásica de loa lóbulos inferiores. Focos de condensación en los lóbulos superiores, más destacado a derecha. Linfonodos mediastínicos levemente aumentados de tamaño. Corazón de tamaño normal. Sonda enteral con extremo distal en abdomen. Hernia hiatal por deslizamiento con gran parte del estómago en el tórax. Bazo aumentado de tamaño.
Impresión: Focos de condensación bilaterales en lóbulos superiores que pueden corresponder a focos infecciosos. Derrame pleural bilateral, moderado a derecha y leve a izquierda asociado a condensación atelectasica de los lóbulos inferiores Gran hernia hiatal. Atermatosis aortica. Esplenomegalia.